Informe de TC de tórax

Descripción de hallazgos:
Árbol traqueo-bronquial principal permeable. Bronquiectasias cilíndricas en el lóbulo inferior derecho, lóbulo medio lóbulo superior derecho y aisladas en el pulmón izquierdo. Divertículo traqueal posterolateral derecho de 26 mm x 40 mm. Pequeño foco de relleno alveolar en segmento basal posterior del lóbulo inferior derecho. Fino retículo periférico en el lóbulo inferior derecho, asociado a vidrio esmerilado y engrosamiento septal. No se observa nódulos pulmonares sospechosos. Pequeños nódulos bilaterales de hasta 3 mm. Superficiales pleurales y pericardio sin alteraciones. Corazón de tamaño normal. Grandes vasos mediastínicos de trayecto y calibre normales. No se observa linfonodos mediastínicos aumentados de tamaño. Esqueleto torácico sin lesiones traumáticas ni destructivas. Nódulo sólido suprarrenal izquierdo de 30 mm, con densidades en promedio de -10 UH.

Impresión:
Pequeño foco de relleno alveolar basal posterior en lóbulo inferior derecho. Bronquiectasias bilaterales, mayores a derecha. Los hallazgos descritos en el parénquima pulmonar del lóbulo inferior derecho pueden ser origen residual inflamatorio. Pequeños nódulos pulmonares bilaterales de naturaleza indeterminada. Nódulo suprarrenal izquierdo con caracteres de adenoma.